TC DE TÓRAX
HALLAZGOS: Árbol traqueo-bronquial principal permeable. Escasos nódulos centrolobulillares en los ápices pulmonares, sin cambios respecto a estudio previo. Nódulos sólidos, uno de ellos triangular de 4 mm el segmento basal posterior del LII (imagen 194), sin variaciones. El resto es de 3 mm en el segmento apical del LSD (imagen 87), anterior del LSD (imagen 90) y en el segmento superior del LID (imagen 194), sin cambios. Tenue retículo subpleural asociado a engrosamiento septal en el segmento anterior del LSD y en el segmento lateral del lóbulo medio, post-actínicos. Mínimo enfisema centrolobulillar. Superficies pleurales y pericardio sin alteraciones. Corazón de tamaño normal. Grandes vasos mediastínicos de trayecto y calibre normales. No se observa linfonodos mediastínicos ni axilares aumentados de tamaño. Esqueleto torácico sin lesiones traumáticas ni infiltrativas evidentes. Nódulos mamarios bilaterales, sin cambios. No se identifica remanente tiroídeo.
IMPRESIÓN DIAGNÓSTICA: Nódulos pulmonares, sin cambios respecto a estudio previo. Cambios post-actínicos pulmonares a derecha.